TC de tórax

Descripción de hallazgos:
Se obtuvo buena representación de la arteria pulmonar y sus ramas, el tronco de la arteria pulmonar es de calibre normal, su diámetro es de 2.5 cm, se demuestra adecuada permeabilidad hasta el nivel subsegmentario. La aorta ascendente se ve difusamente dilatada alcanzando un diámetro de 5.2 cm, sin imagen de disección. Hay algunas placas ateromatosas calcificadas en la aorta descendente, que no comprometen el lumen. Aorta descendente de calibre normal. No observo adenopatías mediastínicas. No observo derrame pleural. Corazón de tamaño normal. No hay alteraciones pericárdicas. Se observa calcificaciones en el plano de la válvula aórtica.

Impresión:
Examen negativo para tromboembolismo pulmonar. Dilatación aneurismática de la aorta ascendente.